Hallazgos:
Tubo de traqueostomía a 45 mm de la carina. Tubo de drenaje pleural izquierdo sin cambio de posición respecto a tomografía previa. Dos tubos de drenaje pleural derechos, ambos con extremo distal en espacio pleural de la región posterior del hemitorax superior. Escaso neumotórax derecho, de franca menor cuantía, en el espesor del derrame. Derrame pleural derecho loculado de menor cuantía, con componente intracisural sin cambios. Derrame pleural izquierdo loculado y tabicado, de leve menor cuantía.. Corazón de tamaño normal. Derrame pericárdico leve, con persistencia del realce de las hojas pericárdicas. Neumomediastino residual. Colección mediastínica anterior, paraesofágicas y para-aórtica, se muestran menos definidas y de leve menor tamaño. Catéter venoso central subclavio izquierdo con extremo distal en vena braquiocéfalica izquierda sin cambios de posición, con persistencia de imagen sugerente de trombo adyacente al segmento distal del catéter. Mayor enfisema de partes blandas de la pared torácica derecha. Colección líquida en las partes blandas profundas en la región axilar y subescapular izquierda, de menor tamaño.

Impresión:
Empiema bilateral loculado, de menor cuantía que en estudio previo. Neumotórax derecho leve. Derrame pericardico leve. Colección de partes blandas en región axilar y subescapular izquierda de menor tamaño. Trombosis venosa braquiocefálica izquierda. Resto sin variaciones significativas.